TOMOGRAFÍA COMPUTADA DE TÓRAX
HALLAZGOS: Arbol traqueobronquial principal permeable. Bronquiectasias en segmentos apical y anterior del LSD, apicoposterior y anterior del LSI, lóbulo medio y língula, asociados a bandas parenquimatosas y disminución de volumen. Áreas de atenuación en mosaico con disminución de estructuras vasculares en las áreas de menor densidad. Bandas parenquimatosas y subpleurales en la periferia de los lóbulos inferiores asociadas a algunas bronquielectasias a izquierda. No se observan nódulos sospechosos. Superficies pleurales sin alteraciones. Mínima cantidad de líquido pericárdico. Grandes vasos mediastínicos de calibre y trayecto normales. Ateromatosis cálcica aórtica y de vasos supra aórticos. No se observan linfonodos mediastínicos aumentados de tamaño. Secuelas de fractura en los arcos anteriores de la tercera y cuarta costilla a izquierda. Pequeña hernia hiatal por deslizamiento.
IMPRESIÓN: Bronquiectasias y atelectasias en lóbulos superiores, lóbulo medio y língula, posiblemente cicatriciales. Signos sugerentes de bronquiolitis constrictiva. Ateromatosis cálcica aórtica y de vasos supra aórticos.